Tomografía computada de tórax

Hallazgos:
Examen técnicamente adecuado, con buena opacificación de la arteria pulmonar y sus ramas. No se observa defectos de llenado en el árbol arterial pulmonar principal compatibles con trombos. El tronco de la arteria pulmonar de calibre normal, mide 28 mm. Dilatación del VI, mide aproximadamente 58 mm. Calcificaciones coronarias. No se observa derrame pericárdico. Stent en arteria CD. Aorta de calibre normal, con placas calcificadas en el arco y plano valvular aórtico. Ateromatosis cálcica de vasos supraaórticos. Adenopatías paratraqueales superiores e inferiores derechas e hiliares derechas de hasta 21 mm. Derrame pleural laminar derecho. Tubo endotraqueal a 60 mm de la carina. Vía aérea central permeable, engrosamiento difuso de las paredes bronquiales. Engrosamiento septal liso del LSD. Pequeños focos de relleno alveolar y densidades nodulares centrolobulillares peribroncovasculares en los segmentos anterior y apical del lóbulo superior derecho. Atelectasia parcial del lóbulo inferior derecho y completa del lóbulo inferior izquierdo, contenido hipodenso en bronquios segmentarios y subsegmentarios. Nódulo sólido de 6 mm en el segmento apical del LSD (imagen 50), otro de 5 mm en el segmento lateral (imagen 219) del lóbulo medio. Enfisema pulmonar paraseptal sustancial y centrolobulillar moderado. Catéter venoso central derecho con extremo distal en vena cava superior. Sonda de alimentación avanzada hasta estómago. Secuelas de fractura por aplastamiento del cuerpo vertebral de T12. Calcificaciones en las partes blandas perihumerales derechas. Engrosamiento parietal del tercio medio del esófago, no bien caracterizable en este estudio angiográfico, impresiona existir un tejido con densidad partes blandas paraesofágico derecho a la altura de la emergencia de los troncos supraaórticos, no se delimita un claro plano de clivaje entre éste, la pared posterior de la tráquea y la vena ácigos, se asocia a aumento de la atenuación del tejido adiposo mediastínico adyacente derecho, que se continúa en la región cervical inferior ipsilateral, siguiendo el espacio carotídeo, con discreta disminución de calibre de la AC común.

Impresión:
Examen sin evidencias de tromboembolismo pulmonar. Engrosamiento parietal del esófago torácico, asociado a tejido de partes blandas, aumento de atenuación del tejido adiposo mediastínico y cervical inferior derecho, pudiera ser de origen inflamatorio o neoplásico. Se sugiere complementar estudio con tomografía computada de cuello con contraste. Pequeños focos de relleno alveolar en el lóbulo superior derecho. Adenopatías mediastínicas e hiliares derechas. Engrosamiento septal del lóbulo superior derecho, pudiera corresponder a obstrucción linfática o linfangitis. Pequeños nódulos pulmonares en el LSD y lóbulo medio, de naturaleza indeterminada. Atelectasia lobar inferior izquierda y parcial del lóbulo inferior derecho, con signos de obstrucción bronquial por secreciones. Enfisema pulmonar. Dilatación ventricular izquierda. Ateromatosis aortocoronaria.